INFORME DE TC DE TÓRAX

DESCRIPCIÓN DE HALLAZGOS:
La pared posterior del tercio inferior del esternón tiene una separación de aproximadamente 2 mm con la pared del ventrículo derecho. Aumento de tamaño de la aurícula izquierda. Válvula mitral con calcificaciones. Grandes vasos mediastínicos de trayecto y calibre normal. Pulmones bien insuflados, sin sombras de condensación. Nódulo de 12 mm con una calcificación excéntrica en el segmento anterior del lóbulo superior izquierdo, Nodulo solido de 4,5 mm en el segmento posterior del lobulo superior derecho. Nódulo calcificado de 3 mm en el segmento posterior del lóbulo superior derecho, Árbol tráqueo-bronquial principal permeable. No se observa derrame pleural. No se observa linfonodos mediastínicos aumentados de tamaño. Aorta con calcificaciones parietales leves. Cifosis y escoliosis dorsal.